Tomografía computada de tórax
Hallazgos: Examen técnicamente adecuado, con buena opacificación de la arteria pulmonar y sus ramas. No se identifica medio de contraste en una arteria subsegmentaria basal posterior derecha. Se ha repermeabilizado la arteria subsegmentaria con un trombo central visualizado en el examen previo. Tronco de la arteria pulmonar de 32 mm de diámetro. Cámaras cardiacas de tamaño conservado, con relación VD/VI < 1. No se identifican linfonodos mayores de 10 mm. Vía aérea central permeable En el parénquima pulmonar han disminuido en extensión los focos de condensación, actualmente se identifican focos de vidrio esmerilado y focos de condensación que comprometen todos los lóbulos pulmonares de predominio en lóbulos superiores.
Impresión: Defecto de llene de una rama subsegmentaria sugerente de tromboembolismo pulmonar, y menos probablemente de flujo lento. Neumonía multifocal con menor extensión y densidad que en estudio previo.